ANTECEDENTES:
Tumor mediastínico. Atelectasias bibasales.

HALLAZGOS:
Tubo traqueal bien situado. Ascenso del hemidiafragma derecho. Atelectasia de gran parte del lóbulo inferior y leve derrame pleural. No se observa obstrucción en la vía aérea. Ha aparecido una condensación de aspecto nodular en el lóbulo superior derecho de 17 mm (imagen 110). Aorta torácica y arteria pulmonar sin cambios. Aterosclerosis aórtica y coronaria. La masa mediastínica ha disminuido de tamaño, mide hasta 7 cm el eje axial y media 9,5 cm. Corazón de tamaño normal. Leve cantidad de líquido pericárdico. Sonda enteral avanzada abdomen. Estructura ósea sin lesiones destructivas o infiltrativas. Persisten las adenopatías de la región cervical inferior derecha, de menor tamaño. Engrosamiento de las glándulas suprarrenales.